Tomografía computada de tórax
Hallazgos: Cambios de reemplazo valvular aórtico y del arco tipo elephant trunk con anillo protésico metálico. Estudio no gatillado, en este contexto no se identifican imágenes sugerentes de pseudoaneurismas o leaks en relación a los sitios de anastomosis de vasos coronarios, de aorta distal o en relación al plano valvular protésico. Aumento densidad de los tejidos blandos periaórticos en raíz y aorta ascendente, definiéndose hacia el aspecto más caudal del mediastino anterior una pequeña colección líquida con escasas burbujas de gas, que mide aproximadamente 29 x 16 x 34 mm en sus diámetros principales. Leve neumomediastino y enfisema en las partes blandas de la región retroesternal, pared torácica anterior derecha y región axilar ipsilateral. Discreto engrosamiento del pericardio, como hallazgo esperable en contexto postquirúrgico reciente. Leve derrame pleural bilateral, algo mayor izquierda. Tráquea y bronquios principales permeables. En parénquima pulmonar se identifica un pequeño foco de condensación en el segmento basal lateral del lóbulo inferior derecho y algunas opacidades nodulares de distribución peribronquial en lóbulo superior derecho, segmento lateral del lóbulo medio y en segmentos superior y basal lateral del lóbulo inferior derecho. Atelectasias bibasales. Leve dilatación del VI. No se identifican adenopatías mediastínicas. Esqueleto torácico sin cambios. Suturas metálicas de esternotomía continuas, con adecuado afrontamiento esternal.
Impresión: Foco de condensación y opacidades nodulares pulmonares derechas, de aspecto inflamatorio infeccioso. Cambios postquirúrgicos de reemplazo valvular aórtico reciente, identificando una pequeña colección en mediastino anterior , leve neumoperitoneo y enfisema de las partes blandas de la pared torácica anterior. Leve derrame pleural bilateral. Resto del estudio sin cambios significativos.